TOMOGRAFÍA COMPUTADA DE TÓRAX

DESCRIPCIÓN DE HALLAZGOS:
Etapificación cáncer de colon. Hallazgos. Vía aérea principal permeable. No se observa focos de condensación. Pequeña opacidad nodular en vidrio esmerilado subpleural de 7 mm en el segmento superior del lóbulo inferior derecho (206), que no estaba presente en bases pulmonares de TC de abdomen de 2017. Bandas atelectásicas en língula y lóbulo medio. Grandes vasos mediastínicos permeables y de calibre normal. Placas de ateroma calcificadas y no calcificadas parietales aórticas. A atención escasa representación del lumen de las venas yugulares internas, lo que puede traducir secuelas de trombosis. No se observa derrame pleural. Corazón de tamaño conservado. No se observa derrame pericárdico. Calcificaciones coronarias. No se identifican adenopatías. Imagen nodular ovalada con densidad de liquido en el mediastino anterior, adyacente a la aorta ascendente, de 18 mm, que puede corresponder a un receso pericárdico o a un pequeño quiste pericárdico. Sin lesiones óseas de carácter infiltrativo. Leve aumento de tamaño de la glándula tiroides. Muy pequeña hernia hiatal por deslizamiento.

IMPRESIÓN:
Pequeño nódulo en vidrio esmerilado del lóbulo inferior derecho, de naturaleza indeterminada. Se sugiere controlar en 6 a 12 meses. Ateromatosis aortocoronaria. Pequeña hernia hiatal. Bocio leve.